Informe de TC de tórax
Descripción de hallazgos: Vía aérea principal permeable. No se observa focos de condensación ni nódulos sospechosos. No se identifica derrame pleural. Grandes vasos de calibre conservado. No se observa placas ateromatosas calcificadas significativas en la aorta. Corazón aumentado de tamaño por crecimiento de las aurículas, especialmente de la aurícula izquierda. Gruesas calcificaciones del anillo mitral. No se observa derrame pericárdico. En el mediastino anterior a izquierda se observa un nódulo sólido bien delimitado de aproximadamente 11 mm, sin alteraciones del tejido circundante. Esqueleto torácico sin lesiones destructivas. Nódulos hipodensos en el lóbulo hepático izquierdo, posiblemente quistes, el mayor de 18 mm.
Impresión: Cardiomegalia y signos de valvulopatía mitral. Nódulo mediastínico anterior izquierdo, que puede corresponder a linfonodo o ser de origen tímico.